DESCRIPCIÓN DE HALLAZGOS:
Árbol traqueo bronquial principal permeable. Parénquima pulmonar sin imágenes de condensación. Pequeño nódulo sólido de 2 mm en el segmento superior del lóbulo inferior derecho (img 91). Nódulo de 4 mm en el segmento lateral del lóbulo medio (Img 88) No se observa derrame pleural. Corazón de tamaño normal. No se observa derrame pericárdico. Grandes vasos mediastínicos son de trayecto y calibre normales. No se observan linfonodos mediastínicos aumentados de tamaño. Esqueleto torácico sin lesiones destructivas.

IMPRESIÓN:
Pequeños nódulos pulmonares derechos de aspecto indeterminado.